Informe de TC de tórax

Hallazgos:
Árbol tráqueo-bronquial principal permeable. Pulmones bien insuflados, sin imágenes de condensación. Quiste de 19mm. en segmento lateral del lóbulo medio. No se observa derrame pleural. Nódulo subpleural de 7mm. en lóbulo medio, probablemente benigno. Grandes vasos mediastínicos de trayecto y calibre normal. Placas de ateroma calcificadas en arco aórtico y arterias coronarias. No se observa linfonodos mediastínicos aumentados de tamaño. Corazón de tamaño normal.

Impresión diagnóstica:
Ateromatosis cálcica de arco aórtico y arterias coronarias.